Tomografía computada de tórax
Hallazgos: Discreto patrón micronodular en los lóbulos superiores, asociado a aumento de grosor del intersticio axial peribroncovascular y septal, particularmente en el lobulo superior derecho. Algunos nódulos pulmonares calcificados en ambos pulmones. En las bases pulmonares se observa también algunos septos engrosados y densidades irregulares de aspecto intersticial. Pequeños conglomerados de adenopatías hiliares bilaterales con calcificaciones centrales, provocando disminución de calibre los tres bronquios segmentarios del lobulo superior derecho, bronquio del lobulo medio, bronquio segmentario basal anteromedial del lobulo inferior izquierdo y completa obliteración de la división superior del bronquio del lóbulo superior izquierdo. También provocan discreta estenosis proximal en ambas arterias interlobares. Adenopatías mediastínicas aumentadas en numero y tamaño, de hasta 13 mm, con algunas calcificaciones en su espesor. Corazón de tamaño normal. Calcificaciones en arterias coronarias Ateromatosis calcica de la aorta. En forma incidental se identifica hidroureteronefrosis izquierda.
Impresión diagnóstica: Los hallazgos descritos son compatibles con neumoconiosis (silicosis o enfermedad del carbón), con lesiones estenosantes bronquiales y vasculares secundarias a conglomerados de adenopatías hiliares. Ateromatosis calcica aortica y coronaria.